Tomografía computada de tórax
Hallazgos: Árbol traqueo-bronquial principal permeable. Persisten nódulos pulmonares bilaterales, en el segmento basal anteromedial del lóbulo inferior izquierdo se observa nódulo sólido que ha aumentado de tamaño respecto a estudio previo, de 11 a 12 mm en su diámetro máximo (imagen 240), el resto de los nódulos sin variaciones significativas de tamaño. No han aparecido nuevos nódulos. Secuelas de cirugía pulmonar en la base pulmonar derecha. No se observa imágenes de condensación pulmonar. Líquido laminar pleural derecho residual. Corazón de tamaño normal. Grandes vasos mediastínicos de calibre y trayecto conservado. No se observa adenopatías mediastínicas. Imágenes escleróticas en apófisis espinosa de T2, lámina izquierda de T4, sexto arco costal derecho, escápula izquierda y cabeza humeral derecha, de aspecto no agresivo.
Impresión diagnóstica: Nódulos pulmonares bilaterales, uno de ellos con discreto aumento de tamaño respecto a estudio previo, el resto estable.